TC de tórax

Hallazgos:
Vía aérea principal permeable. No se observan focos de condensación ni nódulos de aspecto sospechoso. Escasas impactaciones mucosas bronquiales bilaterales. En especial no se observa enfisema pulmonar. Superficies pleurales lisas. No se observa derrame pleural. Corazón de tamaño normal. Grandes vasos del mediastino de calibre normal. Linfonodos mediastínicos de tamaño normal. Esqueleto torácico sin lesiones traumáticas ni destructivas. Suturas metálicas esternales. Hernia diafragmática posterior izquierda con contenido adiposo.

Impresión diagnóstica:
Examen sin hallazgos patológicos significativos.